TC DE TÓRAX

HALLAZGOS:
Árbol traqueo-bronquial principal permeable. No se observan imágenes de condensación ni nódulos. Superficies pleurales y pericardio sin alteraciones. Corazón de tamaño normal. Grandes vasos mediastínicos de trayecto y calibre normales. No se observan linfonodos mediastínicos aumentados de tamaño. Esqueleto torácico sin lesiones traumáticas ni infiltrativas evidentes.

IMPRESIÓN DIAGNÓSTICA:
Examen sin hallazgos sugerentes de diseminación de su enfermedad en el tórax.